Informe de TC de tórax
Hallazgos: Arbol traqueo-bronquial principal permeable. Engrosamiento bronquial bilateral, con presencia de algunas bronquiectasias cilíndricas en lóbulos inferiores y zonas de impactación mucosa en língula y lóbulos inferiores. Pequeños nódulos centrolobulillares mal definidos bilaterales, con escasas imágenes de árbol en brote, mayor en relación al segmento posterior del lóbulo inferior derecho. Nódulo de 7 mm en relación al segmento lingular superior con tenue vidrio esmerilado excéntrico. Otros pequeños nódulos derechos menores de 4 mm. Corazón de tamaño conservado. Grandes vasos mediastínicos de trayecto y calibre conservado. El tronco de la arteria pulmonar mide 23 mm aproximadamente. Ateromatosis cálcica aórtica y de troncos supraaórticos. Nódulo sólido homogéneo, bien definido de 32 x 28 mm mediastínico anterior, en íntimo contacto con el pericardio, sin un plano de clivaje con esta estructura, a la altura del tracto de salida del ventrículo derecho. Linfonodos mediastínicos e hiliares derechos, menores de 10 mm. Pequeño nódulo hipodenso tiroideo izquierdo de 5 mm. Esqueleto torácico sin lesiones. No se visualiza el riñón izquierdo. Imagen hipodensa con leve refuerzo periférico en el polo superior del riñón derecho.
Impresión diagnóstica: Bronquiectasias bibasales y signos inflamatorios bronquiales bilaterales. Nódulo sólido mediastínico anterior, de origen indeterminado, puede corresponder a timoma o a adenopatía. Pequeños nódulos pulmonares de naturaleza indeterminada. La imagen focal hipodensa descrita en relación al riñón derecho puede ser de origen inflamatorio o neoplásico. Ateromatosis aórtica y de troncos supraaórticos.